Informe de TC de tórax
Hallazgos: Artefacto por movimiento lo que limita la calidad de la imagen. Árbol traqueo-bronquial principal permeable. No se observa focos de condensación. Opacidad reticulares bibasales, que no desaparecen con el cambio de posición, de mayor cuantía respecto a estudio previo. Imagen aislada de enfisema en el segmento basal anterior del lóbulo inferior derecho, sin cambios. Nódulo subpleural sólido en el segmento lateral del lóbulo inferior izquierdo de 4 mm (imagen 152), sin cambios. No se observan otros nódulo mayores a 4 mm. No se observa engrosamientos ni derrame pleural. Corazón de tamaño normal. No se observa engrosamiento ni derrame pericárdico. Vasos mediastínicos de trayecto normal. Como variante anatómica se observa nacimiento aórtico de la arteria vertebral izquierda. No se observa linfonodos mediastínicos o hiliares aumentados de tamaño. El esqueleto torácico no presenta lesiones óseas traumáticas ni destructivas. Algunos cambios degenerativos en la columna dorsal, sin cambios. Quistes hepáticos de hasta 9 mm en el lóbulo hepático izquierdo, sin cambios.
Impresión diagnóstica: Discreto aumento de las opacidades reticulares basales, que puede estar en contexto de enfermedad pulmonar difusa leve. Nódulo pulmonar izquierdo sin cambios. Quistes hepáticos simples, sin cambios